ANTECEDENTES: Derrame pleural. Lesiones pulmonares. Enfermedad 3 leucocitos diseminada. Control.
HALLAZGOS: Tráquea y bronquios: Obstrucción central en el bronquio principal izquierdo por secreciones. Parénquima: Nódulos bilaterales de leve menor tamaño. Atelectasia y condensación en los lóbulos inferiores, mayor a izquierda y de leve menor cuantía que en estudio previo. Pleural: Tubo de drenaje pleural en el tercio medio hacia posterior. Disminución del derrame izquierdo. Aparición de hemotórax con coágulos en la región posterobasal. Leve neumotórax distribuido hacía anterior y lateral. Derrame pleural derecho sin cambios. Aorta torácica y arteria pulmonar de calibre conservado. Aterosclerosis aórtica y coronaria. Vía venosa en vena cava superior. Corazón normal. Linfonodos mediastínicos e hiliares sin alteraciones. Esófago: Sonda enteral. Estructura ósea: Artropatía del manubrio con el cuerpo esternal sin cambios y sin signos inflamatorios. Fracturas costales antiguas. Pared torácica: Leve edema.
IMPRESIÓN: Obstrucción del bronquio principal izquierdo por secreciones. Atelectasia y condensación basal bilateral de leve menor cuantía. Nódulos pulmonares sin variaciones. Leve hemotórax izquierdo. Leve neumotórax izquierdo. Resto del estudio sin cambios.